Informe de TC de tórax

Antecedentes:
Infarto de pared inferior. Obs tromboembolismo pulmonar.

Hallazgos:
En el territorio vascular pulmonar no se observan defectos de llene que sugieran trombos. El tronco de la arteria pulmonar está aumentada de calibre, mide 37 mm. Corazón de tamaño normal. La relación VD - VI es menor de 1. Leve cantidad de líquido pericárdico. Aorta torácica con leve dilatación de dos su porción ascendente, mide 42 mm. La aorta descendente mide 30 mm. Aterosclerosis aórtica y de arterias coronarias. No se observan adenopatías hiliares o mediastínicas. Tráquea y bronquios permeables. Secreciones traqueobronquiales. No se observan focos de condensación ni nódulos sospechosos. Opacidades lineales aspecto atelectásico en el lóbulo inferior izquierdo. Superficies pleurales normales, sin derrame. Estructura ósea sin lesiones.

Impresión diagnóstica:
Examen sin hallazgos sugerentes tromboembolismo pulmonar. Aumento calibre de la arteria pulmonar sospechoso de hipertensión. Leve dilatación de aorta ascendente. Aterosclerosis aórtica y coronaria.